Tomografía computada de tórax

Hallazgos:
Árbol traqueo-bronquial principal permeable. Pulmones sin imágenes de condensación ni nódulos sospechosos. Nódulos calcificados de menos de 3 mm en el LSI, benignos. Bandas atelectásicas en segmentos basales posteriores de los lóbulos inferiores, asociadas a mínimas bronquiolectasias a izquierda. Superficies pleurales y pericardio sin alteraciones. Corazón de tamaño normal. Grandes vasos mediastínicos de trayecto y calibre normales. No se observa linfonodos mediastínicos aumentados de tamaño. Dos nódulos tiroideos bilaterales, hipodensos, el mayor de 11 mm a derecha. No se observa lesiones óseas traumáticas ni infiltrativas.

Impresión:
Examen sin evidencia de diseminación del primario conocido. Nódulos tiroideos bilaterales.